Hallazgos: Tráquea y bronquios principales permeables. No se observan focos de condensación. Los numerosos pequeños nódulos pulmonares bilaterales de distribución aleatoria se observan de similar tamaño que en estudio previo. No se observan nuevos nódulos pulmonares. Líquido pleural laminar derecho, calcificación pleural basal posterior derecha. Derrame pericárdico leve. Corazón de tamaño normal. Tronco pulmonar de tamaño aumentado, mide 30 mm de diámetro. Catéter central periférico derecho con extremo distal en vena cava superior. No se identifican linfonodos mediastínicos, hiliares ni axilares aumentados de tamaño. Resto sin cambios significativos que consignar.
Impresión diagnóstica: Nódulos sólidos pulmonares estables. Derrame pericárdico leve.